Tomografía computada de tórax
Descripción de hallazgos: Traquea y bronquios principales de calibre conservado y permeables. Aorta, tronco de la arteria pulmonar y vasos supraaórticos de calibre conservado y permeables. Cavidades cardiacas sin alteraciones No se observan linfonodos mediastínicos aumentados de tamaño. Esófago intratorácico sin alteraciones. Areas de vidrio esmerilado parchados en ambos lóbulos superiores y lóbulo medio Pequeño nódulo pulmonar de 4 mm paracisural en el segmento superior del lóbulo inferior derecho. Condensaciones atelectásicas bibasales, asociado a leve derrame pleural.
Impresión: Areas de vidrio esmerilado parchado en ambos lóbulo superiores, que pudieran corresponder a origen infeccioso. Condensaciones atelectásicas bibasales. Leve derrame pleural bibasal. Nodulo pulmonar paracisural derecho de aspecto benigno